Hallazgos: Vía aérea principal permeable. No se observa condensaciones ni derrame pleural, tampoco nódulos pulmonares. Grandes vasos mediastínicos permeables y de calibre normal. Corazón de tamaño normal, no se observa derrame pericárdico. Tejido tímico en mediastino anterior. No se observan adenopatías según criterio de tamaño. Sin lesiones óseas de carácter agresivo.
Impresión: Sin evidencia de diseminación torácica.